Descripción de hallazgos:
Tráquea y bronquios fuentes permeables. Múltiples nódulos y masas pulmonares sólidos, de márgenes espiculados, varios de ellos con cavitaciones, la gran mayoría ha aumentado significativamente de tamaño respecto a estudio previo, a modo de ejemplo, la lesión de mayor tamaño ubicada en el segmento basal posterior del lóbulo inferior derecho actualmente mide 48 mm y previamente medía 34 mm. No se observa derrame pleural ni neumotórax. Grandes vasos mediastínicos de calibre conservado. Origen aberrante de la arteria subclavia derecha como variante anatómica. Placas de ateroma parcialmente calcificadas parietales aórticas y en troncos supraaórticos. Corazón de tamaño normal. Linfonodos mediastínicos de tamaño conservado. Reservorio de quimioterapia en pared torácica anterior derecha, con catéter con extremo en vena cava superior. Persiste imagen esclerótica en cuerpo vertebral T8, sin variaciones significativas.

Impresión diagnóstica:
Nódulos y masas pulmonares bilaterales, compatibles con implantes secundarios, de mayor tamaño que en examen previo. Ateromatosis cálcica aórtica y de troncos supraaórticos.